Informe de TC de tórax
Hallazgos: Examen técnicamente adecuado, con buena opacificación de la arteria pulmonar y sus ramas. No se observan defectos de llene en el árbol arterial pulmonar compatibles con trombos. Tronco de la arteria pulmonar de 34 mm de diámetro. Cardiomegalia. Relación VD/VI < 1. Severa dilatación auricular izquierda, con diámetro transverso de 9cm., observando en su interior un trombo 40 x 50 x 27mm. Calcificaciones en los planos valvulares mitral y aórtico. No se observa derrame pericárdico. Ateromatosis cálcica aórtica. No se observa linfonodos mediastínicos aumentados de tamaño. Dos imágenes densas de 11mm cada una en el esófago distal, inespecíficas. Leve cantidad de derrame pleural bilateral. Árbol traqueo-bronquial principal permeable. Leve engrosamiento septal y del intersticio peribroncovascular, en el contexto de congestión pulmonar. Atelectasias subsegmentarias en los lóbulos inferiores. Nódulo pulmonar derecho en el segmento lateral del lóbulo medio, paracisural. Fractura consolidada del arco posterior de la primera costilla izquierda.
Impresión: Cardiomegalia.Severa dilatación auricular izquierda, con gran trombo en su interior. Hipertensión pulmonar. Ateromatosis cálcica aórtica. Leve cantidad de derrame pleural bilateral. Signos de congestión pulmonar.